DESCRIPCIÓN DE HALLAZGOS: Examen técnicamente adecuado, con buena opacificación de la arteria pulmonar y sus ramas. No se observan defectos de llene en el árbol arterial pulmonar compatibles con trombos. Tronco de la arteria pulmonar de 27 mm de diámetro. Cámaras cardiacas de tamaño conservado, con relación VD/VI < 1. Grandes vasos mediastínicos sin alteraciones. No se observan linfonodos mediastínicos aumentados de tamaño. Superficies pleurales y pericardio sin alteraciones. Árbol traqueo-bronquial principal permeable. Extenso compromiso parenquimatoso difuso bilateral, de predominio periférico, caracterizado por extensas áreas de vidrio esmerilado, sin imágenes de condensación. No se identifican nódulos sospechosos. Esqueleto torácico sin lesiones de aspecto agresivo. En los cortes visibles del abdomen se identifica disminución difusa de la densidad hepática.
IMPRESIÓN: Examen sin evidencias de tromboembolismo pulmonar. Hallazgos altamente sugerentes de neumonía COVID 19. Esteatosis hepática.